TC de tórax

Descripción de hallazgos:
Leve artefacto por movimiento respiratorio. Se logra adecuado contraste de arteria pulmonar y ramas principales. No se observan defectos de llene sugerentes de trombos. Arteria pulmonar a nivel de la bifurcación de calibre normal, mide 24 mm. Cámaras cardíacas de tamaño normal, sin desviación de septo y con relación VD/VI menor a 1. Aorta de calibre conservado. No se observa linfonodos mediastínicos aumentados de tamaño. Linfonodos axialares y supraclaviculares derechos aumentados de tamaño hasta 20 mm. No se observa derrame pleural ni neumotórax. Vía aérea principal permeable. Pulmones bien insuflados, sin imágenes de condensación. Leve aumento de volumen y densidad de los planos muscular y adiposo subcutáneo de la región pectoral y braquial proximal derecha, posiblemente por edema.

Impresión:
Examen sin evidencias de tromboembolismo pulmonar.